TOMOGRAFÍA COMPUTADA DE TÓRAX
DESCRIPCIÓN DE HALLAZGOS: Árbol traqueo bronquial principal permeable. Gran masa mediastínica anterior de 150 x 85 mm, con realce heterogéneo y áreas hipodensas en su interior, sugerentes de necrosis. Desplaza estructuras vasculares y bronquiales del segmento anterior del bronquio superior derecho y el bronquio del lóbulo medio asociado a desplazamiento del mediastino a izquierda y compresión parcial de vasos mediastínicos con disminución del calibre de vena cava superior y del tronco venoso braquiocefalico izquierdo. Septos interlobulillares engrosados en el segmento anterior del lóbulo superior derecho. Atelectasias subsegmentarias en el lóbulo inferior derecho. Grandes vasos mediastínicos de calibre habitual, con desplazamiento por masa mediastínica anterior. Corazón de tamaño normal. Derrame pericárdico, sin realce significativo del pericardio. Numerosos linfonodos de hasta 14 mm en 4º grupo cervical bilateral, supraclaviculares, paratraqueales, paraaórticos y subcarinales, todos de tamaño dentro de rangos normales, pero algunos de ellos con centro necrótico. Adenopatia hiliar derecha de 13 mm en el eje menor.
IMPRESIÓN DIAGNÓSTICA: Masa mediastínica anterior, con realce heterogéneo, sugerente de focos de necrosis asociado a adenopatía hiliar ipsilateral, y mediastínicos bilaterales. Considerar en el diagnóstico diferencial TU de celulas germinales. Parece menos probable un linfoma timico. Derrame pericárdico.